Hallazgos: Traquea y bronquios permeables, de calibre conservado. Enfisema pulmonar centro-lobulillar mayor en los lóbulos superiores. Nódulo de 7 mm en el segmento medial del lóbulo medio. Opacidad nodular periférica de morfología irregular en este mismo segmento. No se observan focos de condensación. Superficies pleurales normales, sin derrame. Grandes vasos mediastínicos de trayecto y calibre normal. Corazón de tamaño normal. Pericardio sin alteraciones. Linfonodo periesofágico inferior levemente aumentado de tamaño, mide 11 mm. No se observan lesiones óseas destructivas.
Impresión diagnóstica: Enfisema pulmonar. Nódulos pulmonares en el lóbulo medio de naturaleza indeterminada. Linfonodo periesofágico aumentado de tamaño, inespecífico.